HALLAZGOS:
Tráquea y bronquios principales permeables. Pequeños focos de condensación confluentes, periféricos, localizados en el segmento posterior del lóbulo superior derecho. Nódulos subpleurales de hasta 4 mm con aspecto de linfonodos intrapulmonares. No se observa derrame pleural ni pericárdico. Corazón de tamaño conservado. Grandes vasos mediastínicos permeables y de calibre conservado. Múltiples adenopatías axilares bilaterales de hasta 17 mm en su eje corto. Otras adenopatías pequeñas en ambas regiones dorsales. No se identifican adenopatías mediastínicas ni hiliares. No se identifican lesiones óseas traumáticas ni infiltrativas. Pequeño nódulo hipodenso tiroideo izquierdo.

IMPRESIÓN:
Pequeños focos de condensación en el lóbulo superior derecho, que pueden ser de origen inflamatorio - infeccioso. Adenopatías axilares bilaterales. Pequeño nódulo tiroideo izquierdo.